TC de tórax
Hallazgos: No se logra buena opacificación de la arteria pulmonar y sus ramas por dificultades técnicas. En estas condiciones no se observan defectos de llene en el árbol arterial pulmonar compatibles con trombos. Tronco de la arteria pulmonar de 26 mm de diámetro. Cámaras cardiacas de tamaño conservado, con relación VD/VI < 1. Calcificaciones coronarias. Ateromatosis cálcica aórtica y de vasos supra aórticos. Linfonodos mediastínicos aumentados de tamaño, paratraqueales superiores e inferiores, subcarinales e hiliares bilaterales de hasta 22 mm. Numerosos nódulos sólidos parenquimatosos de distribución al azar, el mayor de 26 mm ubicado en el lóbulo medio. Algunas opacidades en vidrio esmerilado de predominio hacia las bases, inespecíficas. Leve derrame pleural basal derecho. Pericardio sin lesiones. Árbol traqueo-bronquial principal permeable. Pulmones adecuadamente insuflados, sin imágenes de condensación ni nódulos. Alambres de cerclaje esternal sin signos de complicación.
Impresión: Examen sin evidencias de tromboembolismo pulmonar en este estudio sin adecuada opacificación de la arteria pulmonar y sus ramas. Numerosos nódulos sólidos bilaterales . Linfonodos mediastínicos e hiliares aumentados de tamaño. Leve derrame pleural basal derecho. Ateromatosis cálcica aórtica, de vasos supra aórtico y coronarias.